Hallazgos: Árbol tráqueo-bronquial principal permeable. Grandes vasos mediastínicos de trayecto y calibre normal. Pulmones bien insuflados, sin imágenes de condensación ni nódulos. No se observa derrame pleural. No se observa linfonodos mediastínicos aumentados de tamaño. Corazón de tamaño normal. No se observan imágenes sugerentes de fracturas costales. A nivel del tercio medio del cuerpo del esternón se observa un defecto radiolúcido redondeado, de aproximadamente 25 mm, de contornos bien definidos, escleróticos que impresiona corresponder a un foramen esternal.
Impresión: Examen sin hallazgos patológicos actuales. Foramen esternal.